Tomografía computada de tórax
Hallazgos: El árbol tráqueo bronquial principal se observa permeable. Las estructuras vasculares mediastínicas no presentan alteraciones, salvo algunas placas ateromatosas calcificadas aisladas en el arco aórtico. No se observa linfonodos mediastínicos aumentados de tamaño. Cámaras cardíacas de tamaño normal. Insuflación pulmonar adecuada. No se observa foco de condensación. No se observa nódulos pulmonares. Disminución de los coeficientes de atenuación del hígado compatible con esteatosis hepática.